TC de tórax
Hallazgos: TVP segundo episodio, sospecha de tromboembolismo pulmonar. Hallazgos. Adecuado contraste de la arteria pulmonar y sus ramas principales. No se observa defectos de llene sugerentes de trombos. Tronco arterial pulmonar de calibre normal. Corazón de tamaño normal, con una relación VD/VI menor de 1. No se observa derrame pericárdico. Aorta torácica permeable y de calibre normal. No se identifica adenopatías mediastínicas, hiliares ni axilares. Derrame pleural laminar bilateral. Vía aérea principal permeable. No se observa focos de condensación ni nódulos pulmonares sospechosos. Atelectasias bibasales. Aumento de tamaño de la glándula tiroides a expensas de un nódulo en el lóbulo derecho de aproximadamente 16 mm. Esqueleto torácico sin lesiones destructivas.
Impresión: Sin evidencia de tromboembolismo pulmonar. Nódulo tiroideo derecho. Derrame pleural laminar bilateral.